TOMOGRAFÍA COMPUTADA DE TÓRAX
HALLAZGOS: Árbol tráqueo bronquial principal permeable. Pulmones bien insuflados. Se observan zonas de áreas de condensación ubicadas en el segmento apical y anterior del lóbulo superior derecho, este último asociado a imágenes de árbol en brote. También se observan algunas opacidades en vidrio esmerilado a nivel de la língula e imágenes de árbol en brote en el segmento superior del lóbulo inferior izquierdo. No se observa derrame pleural. Adecuada opacificación de los grandes vasos mediastínicos. La arteria pulmonar mide en su origen 2 cm. No se observan defectos de llene en sus ramas. Corazón de tamaño normal. No observo derrame pericárdico. No observo linfonodos mediastínicos aumentados de tamaño.
IMPRESIÓN DIAGNÓSTICA: Focos de condensación en los segmentos descritos, con compromiso de la vía aérea pequeña, que impresionan de origen infeccioso.